Informe de TC de tórax
Descripción de hallazgos: Tráquea y bronquios principales permeables. En el segmento superior del lóbulo inferior derecho persiste una opacidad parenquimatosa de forma irregular, retráctil, que mide aproximadamente 10 mm, lo que representa una leve disminución de tamaño con respecto al control previo. Finas opacidades centrolobulillares en lóbulos superiores sin cambios. No observo focos de condensación parenquimatosa pulmonar ni nódulos sospechosos. Glándula tiroides aumentada de tamaño de predominio en el lóbulo tiroideo derecho. No observo adenopatías mediastínicas, el corazón y los vasos del mediastino son de calibre y trayecto normales. Imagen del abdomen superior no muestra hallazgos significativos que consignar.
Impresión: Opacidad de aspecto cicatricial del lóbulo inferior derecho.